Tomografía computada de tórax

Descripción de hallazgos:
Tráquea y bronquios principales permeables. Bronquiectasias cilíndricas y varicosas bilaterales, principalmente en el lóbulo inferior derecho, sin cambios. No se observa focos de condensación pulmonar. Opacidad focal en vidrio esmerilado en el segmento ápico - posterior del lóbulo superior izquierdo (imagen 83) de 12 mm, sin cambios significativos. Nódulo sólido en el segmento basal posterior del lóbulo inferior izquierdo (imagen 206) de 6 mm, sin cambios significativos. Opacidad nodular subsólida subpleural del segmento apical de lóbulo superior derecho de 7 mm, del mayor tamaño y densidad que en exámenes previos del 2014 (imagen 73, medía 5 mm). No se observa nuevos nódulos pulmonares. Ha aparecido un tenue vidrio esmerilado subpleural medial en el lóbulo superior derecho. Pleuras y pericardio sin alteraciones. Corazón de tamaño normal. Grandes vasos mediastínicos de calibre normal. Ateromatosis aórtica leve. Linfonodos mediastínicos e hiliares menores de 10 mm. No se observan lesiones óseas destructivas. Tiroides aumentada de tamaño.

Impresión diagnóstica:
Nódulos pulmonares izquierdos sin cambios significativos. Aumento de tamaño de opacidad nodular subpleural del lóbulo superior derecho. Vidrio esmerilado en el lóbulo superior derecho, inespecífico, pudiera ser de origen inflamatorio. Bronquiectasias bilaterales, Bocio difuso. Ateromatosis aórtica.